Hallazgos: Árbol traqueo-bronquial principal permeable. No se observa imágenes de condensación. Pequeñas opacidades nodulares subpleurales de carácter inespecífico. Superficies pleurales y pericardio sin alteraciones. Corazón de tamaño normal. Grandes vasos mediastínicos de trayecto y calibre normales. No se observan linfonodos mediastínicos aumentados de tamaño. Esqueleto torácico sin lesiones traumáticas ni destructivas.
Impresión: Examen sin hallazgos significativos.